Informe de TC de tórax
Hallazgos: Árbol traqueo-bronquial principal permeable. Aumento significativo del derrame pleural bilateral, actualmente de moderada cuantía a derecha y leve a izquierda. Bronquiectasias en la región medial del lóbulo inferior izquierdo, con atelectasia parcial de aspecto cicatricial de dicho lóbulo. Estabilidad en número y tamaño de los nódulos pulmonares, el mayor de ellos ubicado en segmento anterior del lóbulo superior izquierdo, de 4 mm (imagen 130). No han aparecido nuevos nódulos. Pericardio sin alteraciones. Corazón de tamaño levemente aumentado. Vena pulmonar inferior izquierda disminuida de calibre. Como variantes anatómicas se identifica la presencia de arteria subclavia derecha aberrante, nace a nivel del arco aórtico distal y pasa por detrás del esófago. Arteria carótida común y arteria vertebral derecha nacen de un tronco conjunto. Arteria vertebral izquierda nace directamente del arco aórtico. No se observa linfonodos mediastínicos aumentados de tamaño. Esófago dilatado y con contenido hidroaéreo. Hernia hiatal por deslizamiento. Esqueleto torácico sin lesiones traumáticas ni infiltrativas. Bocio multinodular, sin cambios. Catéter de quimioterapia en hemitórax derecho, con extremo distal en vena cava superior.
Impresión diagnóstica: Derrame pleural bilateral, moderado a derecha y leve a izquierda. Estabilidad en número y tamaño de los nódulos pulmonares. Atelectasia cicatricial y bronquiectasias en el LII. Bocio multinodular.